Antecedentes clínicos de hipoplasia pulmonar del lóbulo inferior derecho congénita. Dextrocardia. Se dispone de tomografía computada del 2016 para comparar. Hallazgos. Tráquea y bronquios permeables. Bronquio rudimentario con fondo ciego dependiente del bronquio fuente derecho. Situs solitus visceral y atrial. No se han agregado áreas de condensación ni lesiones nodulares pulmonares. Pulmón derecho disminuido de tamaño, el pulmón izquierdo presenta hiperinsuflación compensatoria y un patrón de atenuación en mosaico, con menor calibre de las estructuras vasculares en las áreas hipodensas. No se ha agregado derrame pleural. Corazón situado la derecha del tórax, con ápex a la izquierda. No se observa derrame pericárdico. Dispositivo tipo Amplatzer en el septo interauricular. Tronco arterial pulmonar y aorta de calibre conservado. Clips quirúrgicos en relación vena cava inferior y en vena pulmonar inferior derecha con drenaje anómalo. No se identifica adenopatías en mediastino. No se han agregado lesiones óseas.